TC de tórax
Hallazgos: Adecuado contraste de arteria pulmonar y sus ramas principales, Se observa defectos de llene central para las arterias lobares del lóbulo medio, lóbulo inferior derecho y lóbulo superior izquierdo, que se extienden a ramas segmentarias. También se observa defectos de llene ramas segmentarias anterior del lóbulo superior derecho, lingular de lóbulo superior izquierdo, basales anteromedial y lateral del lóbulo inferior izquierdo y subsegmentarias apicales de lóbulo superior derecho compatibles con trombos. Tronco de la arteria pulmonar de 24 mm de diámetro. Cámaras cardíacas de tamaño conservado, con una relación VD - VI menor a 1. Restantes vasos mediastínicos sin alteraciones. No se observan linfonodos mediastínicos aumentados de tamaño. Superficies pleurales y pericardio sin alteraciones. Árbol traqueo bronquial principal permeable. Algunas bandas atelectásicas basales derechas y del lóbulo medio. No se observa focos de condensación ni nódulos pulmonares sospechosos. No se observan lesiones óseas traumáticas ni destructivas.
Impresión diagnóstica: Tromboembolismo pulmonar lobar, segmentario y subsegmentario bilateral, sin signos de sobrecarga ventricular derecha.